TC de tórax

Hallazgos:
Tráquea y bronquios permeables, de calibre conservado. Parénquima pulmonar de estructura normal, sin focos de condensación. Nódulo de 5 mm. en el lóbulo medio. Opacidades lineales de aspecto atelectásico basal derecho. No se observa derrame pleural. Grandes vasos del mediastino de trayecto y calibre conservado. Corazón de tamaño normal. Pericardio sin alteraciones. Linfonodos hiliares y mediastínicos de tamaño normal. No se observan adenopatías supraclaviculares o axilares.

Impresión:
Examen sin hallazgos sugerentes de un compromiso infeccioso en el tórax. Pequeño nódulo pulmonar derecho de naturaleza indeterminada.